Hallazgos: Árbol tráqueo-bronquial principal permeable. Grandes vasos mediastínicos de trayecto y calibre normal. Placa de ateroma calcificadas aorticas. Pulmones bien insuflados, sin imágenes de condensación ni nódulos. Bronquiectasias cilíndricas en segmentos basales de lóbulo inferiores, sin signos inflamatorios asociados asociadas. Opacidades lineales de aspecto atelectásico. Tenue patrón de atenuación en mosaico del parénquima que impresiona en el contexto de cambios obstructivos de la vía aérea distal No se observa derrame pleural. No se observa linfonodos mediastínicos aumentados de tamaño. Corazón de tamaño normal. Cambios degenerativos de columna dorsal. Pequeña hernia hiatal por deslizamiento.
Impresión diagnóstica: Examen sin hallazgos sugerentes de diseminación secundaria en el tórax. Bronquiectasias cilindricas bibasales asociado a signos obstructivos de la vía aérea distal. Ateromatosis aórtica.